Tomografía computada de tórax
Hallazgos: Sepsis grave sin foco, daño hepático crónico. Hallazgos. Vía aérea principal permeable. No se observa focos de condensación ni nódulos pulmonares de morfología sospechosa. Atelectasias posteriores bibasales. No se observa derrame pleural. Grandes vasos mediastínicos permeables y de calibre normal. Corazón de tamaño normal, no se observa derrame pericárdico. No se identifican adenopatías. Catéter central derecho con extremo distal en vena cava superior. No se observa lesiones óseas de carácter agresivo. Fracturas del 9º y 10º arco costales derechos, con signos de consolidación en evolución, no desplazadas.
Impresión: Fracturas costales derechas.